INFORME DE TC DE TÓRAX
HALLAZGOS: Examen técnicamente adecuado, con buena opacificación de la arteria pulmonar y sus ramas. No se observan defectos de llene en el árbol arterial pulmonar compatibles con trombos. Tronco de arteria pulmonar de 27 mm de diámetro. Cámaras cardíacas de tamaño conservado, con relación VD/VI menor a 1. Grandes vasos mediastínicos sin alteraciones. No se observan adenopatías mediastínicas. Árbol traqueo-bronquial principal permeable. Opacidades parcheadas en vidrio esmerilado, algunas de ellas condensantes, de distribución periférica, de predominio en los lóbulos inferiores, que impresionan de similar tamaño que en estudio previo. Ha disminuido el engrosamiento septal liso presente en estudios previos. Superficies pleurales y pericardio sin alteraciones. Esqueleto torácico sin lesiones traumáticas ni destructivas.
IMPRESIÓN DIAGNÓSTICA: Examen sin evidencias de tromboembolismo pulmonar. Neumonía multifocal con patrón típico de COVID 19, de similar y extensión que en estudio previo.